Hallazgos:
Árbol traqueobronquial principal permeable. Pulmones adecuadamente insuflados, sin imágenes de condensación. Nódulo sólido de 5 mm de diámetro en el segmento basal anteromedial del lóbulo inferior izquierdo. Otro nódulo subsólido de 5 mm en el segmento basal lateral del lóbulo inferior derecho (imagen 256). Enfisema paraseptal leve, de predominio en lóbulos superiores, con una bula retroesternal en el lóbulo superior izquierdo de 32 mm. Superficies pleurales y pericardio sin alteraciones. Corazón de tamaño normal. Grandes vasos mediastínicos de trayecto y calibre normales. No se observa linfonodos mediastínicos aumentados de tamaño. Esqueleto torácico sin lesiones.

Impresión:
Pequeños nódulos pulmonares en lóbulos inferiores, de naturaleza indeterminada. Leve enfisema pulmonar.